Descripción de hallazgos:
Vía aérea principal permeable. Leve engrosamiento las paredes bronquiales. No se observan focos de condensación ni nódulos sospechosos. Pequeños nódulos calcificados bilaterales, benignos. Tener retículo subpleural en el aspecto posterior del lóbulo inferior derecho, no visible previamente y que persiste en prono. Superficies pleurales y pericardio sin alteraciones. Corazón de tamaño normal. Grandes vasos mediastínicos permeables y de calibre normal. Reservorio quimioterapia en el tejido celular subcutáneo prepectoral derecho con extremo distal del catéter en unión cavo atrial. No se observan linfonodos mediastínicos ni axilares aumentados de tamaño. Pequeña calcificación mamaria izquierda, sin cambios. Esqueleto torácico sin lesiones de aspecto agresivo.

Impresión diagnóstica:
Sin evidencia de diseminación torácica. Ha aparecido tenue retículo subpleural en el lóbulo inferior derecho, que pudiese estar en contexto de injuria inducida por drogas.